Tomografía computada de tórax

Antecedentes clínicos de Sd horner. Hallazgos. Tráquea y bronquios de calibre normal, permeables. No se identifican lesiones nodulares pulmonares ni áreas de condensación. Trazas de enfisema pulmonar en ambos lóbulos superiores. Pequeños granulomas calcificados no mayores 2 mm bilaterales. No hay evidencias de derrame pleural. Aspecto de lipomatosis mediastínica. Corazón de tamaño normal. Arteria pulmonar de calibre normal. Aorta de calibre y trayecto normal, con pequeñas placas de ateroma calcificadas en cayado. Troncos vasculares supraaórticos de calibres normales. Nódulo sólido bien definido de morfología polilobulada, que presenta realce homogéneo con el contraste, en el mediastínico anterior proyectado en región tímica derecha. Mide 18 mm. No evidencia calcificaciones en su espesor ni invade estructuras adyacentes. No se reconocen adenopatías en el mediastino. Ascenso de la unión esofagogástrica, con caracteres de hernia. No se identifican lesiones óseas destructivas. Nódulo con calcificación periférica en tejido adiposo la región mamaria izquierda de 25 mm.

Impresión diagnóstica:
Lesión sólida en mediastino anterior (prevascular) de probable origen tímico. Trazas de enfisema pulmonar. Hernia hiatal. Leve ateromatosis aórtica.